HALLAZGOS:
Árbol tráqueo-bronquial principal permeable. Grandes vasos mediastínicos de trayecto y calibre normal. Tronco de arteria pulmonar mide 24 mm. Pulmones hipo insuflados, sin imágenes de nódulos. Gruesas bandas atelectásicas bibasales. Moderado derrame pleural bilateral, mayor a derecha. No se observa linfonodos mediastínicos aumentados de tamaño. Corazón aumentado de tamaño. Discreto engrosamiento pericárdico. Leve dilatación de cámaras cardiacas. Nódulo hipodenso del lóbulo tiroideo derecho de 5mm.

IMPRESIÓN:
Moderado derrame pleural bilateral. Discreto engrosamiento pericárdico. Cardiomegalia leve. Nódulo hipodenso del lóbulo tiroideo derecho.